TC de tórax
Descripción de hallazgos: Examen técnicamente adecuado, con buena opacificación de la arteria pulmonar y sus ramas. No se observan defectos de llene en el árbol arterial pulmonar compatibles con trombos. Tronco de la arteria pulmonar de 26 mm de diámetro. Cámaras cardiacas de tamaño conservado, con relación VD/VI < 1. Grandes vasos mediastínicos sin alteraciones. Múltiples adenopatías mediastínicas a nivel paratraqueal inferiores y superiores derecho, sub aórtico, paraaorticas y subcarinales e hiliares bilaterales. Superficies pleurales y pericardio sin alteraciones. Árbol traqueo-bronquial principal permeable. Múltiples opacidades en vidrio esmerilado parcheadas de distribución central y periférica en ambos campos pulmonares, inespecíficas. Nódulos pulmonares bilaterales el mayor de 7mm en el lóbulo medio, de naturaleza indeterminada, sin distribución perilinfática. Atelectasias sub segmentarias bibasales. Esqueleto torácico sin lesiones traumáticas ni infiltrativas evidentes.
Impresión: Examen sin evidencias de tromboembolismo pulmonar. Múltiples adenopatías mediastínicas e hiliares bilaterales. Considerar dentro de los diagnósticos diferenciales síndrome linfoprolifertivo y sarcoidosis. Opacidades en vidrio esmerilado parcheadas bilaterales, inespecíficas. Pueden ser de origen infeccioso, infiltrativo, entro otros. Nódulos pulmonares de naturaleza indeterminada.